TC de tórax
Descripción de hallazgos: Examen técnicamente adecuado, con buena opacificación de la arteria pulmonar y sus ramas. No se observa defectos de llene en el árbol arterial pulmonar compatibles con trombos. Tronco de la arteria pulmonar de 24 mm de diámetro. Cámaras cardiacas de tamaño conservado, con relación VD/VI < 1. Restantes vasos mediastínicos sin alteraciones. Vía aérea principal permeable, los bronquios del pulmón derecho se encuentran ocupados por secreciones. Secreciones y contenido con densidad partes blandas en el lumen de la tráquea el tercio medio, sin identificarse un plano de clivaje adiposo entre la vía aérea y la masa esofágica. Persiste sin cambios significativos el engrosamiento masiforme esofágico de los tercios proximal y medio. Los nódulos centrolobulillares han disminuido en el lóbulo inferior izquierdo pero han aumentado en el lóbulo inferior derecho, con aparición de focos de relleno alveolar, especialmente en los segmentos basales. Se han hecho evidentes algunos nódulos sólidos de distribución al azar, de predominio en lóbulos inferiores, el mayor en el segmento posterior del lóbulo inferior izquierdo mide 8 mm (imagen 286), que impresiona de mayor tamaño que en examen previo. Moderado enfisema centrolobulillar y paraseptal. Algunas bulas subpleurales apicales bilaterales sin cambios. No se identifica neumotórax. No se identifica derrame pleural ni pericárdico. Ha aparecido un engrosamiento pleural en el segmento superior del lóbulo inferior izquierdo. Adenopatías cervicales inferiores y mediastínicas, estables. Estudio con ventana ósea no muestra lesiones traumáticas destructivas en el tórax. Gastrostomía, bien posicionada. Aumento de tamaño de las adenopatías retroperitoneales y leve ascitis.
Impresión diagnóstica: Examen sin evidencias de tromboembolismo pulmonar. Extenso engrosamiento neoplásico del tercio medio y superior del esófago con infiltración del aspecto posterior de la pared de la tráquea, asociado a adenopatías mediastínicas y cervicales inferiores. Aumento del compromiso alveolar en el lóbulo inferior derecho, posiblemente aspirativo y disminución del compromiso centrolobulillar del lóbulo inferior izquierdo. Nódulos pulmonares sólidos bilateralaes compatibles con implantes secundarios. Aparición de engrosamiento pleural basal izquierdo, posiblemente secundario. Moderado enfisema pulmonar con bulas bilaterales.